Hallazgos: Árbol traqueo-bronquial principal permeable. Tráquea desviada a la izquierda, con leve disminución de su calibre en el tercio medio por una masa de 55 mm, ubicada en el lóbulo tiroideo derecho, con realce heterogéneo. Masa pulmonar ubicada en el segmento superior del lóbulo inferior derecho, de bordes irregulares, que mide 85 x 71 x 75 mm en sus diámetros mayores y que se extiende hasta contactar la superficie pleural, sin infiltrar la pared torácica, presenta densidad de partes blandas con realce heterogéneo, infiltra las estructuras broncovasculares segmentarias y subsegmentarias y comprime el bronquio lobar inferior. Nódulos pulmonares sólidos menores de 3 mm ubicados en el segmento apical del LSD y en el segmento apicoposterior de LSI (imágenes 64 y 34, respectivamente). Otro nódulo sólido de 5 mm ubicado en el segmento basal lateral de LID (Imagen 204), de carácter indeterminado. Nódulo subsólido de 9 mm ubicado en el segmento apical del LSD (Imagen 94). Atelectasia en banda lingular derecha. Superficies pleurales y pericardio sin alteraciones, sin derrame. Corazón con aumento de tamaño de la aurícula izquierda. Arteria carótida común derecha y tronco braquiocefálico desplazados hacia lateral. La vena yugular interna derecha también se encuentra desplazada, con disminución de su calibre hacia distal, secundario a masa tiroidea descrita anteriormente. Resto de vasos mediastínicos de trayecto y calibre normales. Ateromatosis cálcica aórtica, de vasos supraaórticos y coronaria, con una placa hipodensa ulcerada en el arco aórtico. Calcificación del anillo mitral. Adenopatía hiliar derecha de 10 mm. No se observa otros linfonodos mediastínicos ni axilares aumentados de tamaño. Imagen esclerótica ubicada en el tercer arco costal anterior derecho, inespecífica. Acuñamiento del paltillo vertebral superior de cuerpo vertebral de T12. Resto de esqueleto torácico sin lesiones traumáticas ni infiltrativas evidentes. Pequeña hernia hiatal por deslizamiento. Colelitiasis. Quistes renales derechos exofíticos de hasta 12 mm.
Impresión: Masa pulmonar del lóbulo inferior derecho, de aspecto neoplásico. Adenopatía hiliar derecha. Masa tiroidea derecha. Ateromatosis aortocoronaria. Colelitiasis. Acuñamiento vertebral de T12.